Hallazgos: Examen con artefacto de movimiento. Traquea y bronquios principales permeables. Tubo endotraqueal a 35 mm de la carina. Pulmones hipo insuflados. Condensación atelectásica completa de ambos lóbulos inferiores y parcial del medio, y ambos lóbulos superiores. Moderado a severo derrame pleural a derecha y leve a izquierda. No se observa linfonodos mediastínicos aumentados de tamaño. Placas ateromatosas calcificadas aorto coronarias y de vasos supra aorticos. Corazón de tamaño normal. Pericardio sin alteraciones. Signos de pseudoartrosis de la cabeza medial de la clavícula izquierda.
Impresión: Condensación atelectásica de ambos lóbulos inferiores y parcial del lóbulo medio y de ambos lóbulos superiores. Derrame pleural bilateral, moderado a severo a derecha y leve a izquierda. Ateromatosis calcica aorto coronaria y de vasos supra aorticos.